Tomografía computada de tórax
Descripción de hallazgos: Vía aérea principal permeable. Leve engrosamiento de las paredes bronquiales. No se observa imágenes de condensación. Algunos nódulos pulmonares bilaterales, de hasta 4 mm. Enfisema paraseptal y centro lobulillar bilateral, algo mayor a derecha. Discretos fenómenos de atrapamiento aéreo. No se observa derrame pleural ni neumotórax. Aorta permeable y de calibre conservado, con placas de ateromas calcificadas parietales y en tronco supraaórticos. Arteria pulmonar de calibre normal. Parte del drenaje pulmonar izquierdo (segmentos apicoposterior, anterior del lóbulo superior y superior del inferior) desembocan en el tronco venoso braquio cefálico izquierdo. Corazón de tamaño normal. Linfonodo paratraqueal inferior derecho de 10 mm. Hernia hiatal por deslizamiento. Pequeña hernia diafragmática posterior bilateral con contenido adiposo.
Impresión: Enfisema pulmonar. Pequeños nódulos pulmonares bilaterales de naturaleza indeterminada. Drenaje venoso pulmonar anómalo parcial izquierdo. Ateromatosis cálcica aórtica y de troncos supraaórticos. Hernia hiatal por deslizamiento.